Tomografía computada de tórax

Hallazgos:
Examen técnicamente adecuado, con buena opacificación de la arteria pulmonar y sus ramas. No se observan defectos de llene en el árbol arterial pulmonar compatibles con trombos. Tronco de la arteria pulmonar de 30 mm de diámetro. Cámaras cardiacas de tamaño conservado, con relación VD/VI < 1. Grandes vasos mediastínicos de calibre y trayecto normales. placas de ateroma calcificadas en el arco aórtico, origen de los vasos supraaórticos y en las arterias coronarias. Adenopatías mediastínicas e hiliares bilaterales de hasta 16 mm. Superficies pleurales y pericárdica sin alteraciones. Árbol traqueo-bronquial principal permeable. Lesión masiforme que ocupa la língula y segmento superior del lóbulo inferior izquierdo, que determina un efecto de masa por compresión de estructuras vasculares adyacentes y amputación de los bronquios segmentarios a ese nivel, asociado a incontables nódulos pulmonares bilaterales de distinto tamaño y de distribución aleatoria, de hasta 25 mm. Engrosamiento septal liso asociado a opacidades en vidrio esmerilado de predominio en ambas bases pulmonares. Atelectasias subsegmentarias bibasales. Fractura por aplastamiento del cuerpo vertebral T2, asociado a múltiples lesiones osteolíticas en los cuerpos vertebrales y elementos posteriores, y los arcos costales izquierdos 5to y 6to, con componente de densidad de partes blandas, la de mayor tamaño en el cuerpo vertebral T11.

Impresión diagnóstica:
Examen sin evidencias de tromboembolismo pulmonar. Lesión masiforme de aspecto neoplásico en la língula y lóbulo inferior izquierdo. Incontables nódulos pulmonares bilaterales, adenopatías mediastínicas y lesiones costo-vertebrales compatibles con implantes secundarios. Ateromatosis aorto-coronaria.